Tomografía computada de tórax

Antecedentes clínicos:
Tumor testicular derecho en etapificación.

Hallazgos:
Vía aérea principal permeable. No se observa focos de condensación ni nódulos pulmonares, tampoco derrame pleural. Grandes vasos mediastínicos permeables y de calibre normal. Corazón de tamaño normal, no se observa derrame pericárdico. No se identifica adenopatías hiliares ni mediastínicas. Esqueleto torácico sin lesiones de carácter agresivo.

Impresión:
Sin evidencia de diseminación torácica.